TC DE TÓRAX

HALLAZGOS:
Vía aérea principal permeable. No se observan imágenes de condensación Aparicion de un nodulo peribronquial , en el segmento posterior del lobulo superior derecho , que mide 7 mm Fina banda atelectásica en lóbulo inferiores. Superficie pleural y pericárdica sin alteraciones. Corazón de tamaño normal. Grandes vasos mediastínicos de calibre conservado.Pequeñas placas de ateroma calcificadas aortica Corazón de tamaño normal. No se observan linfonodos mediastínicos aumentados de tamaño. Esqueleto óseo sin alteraciones.

IMPRESIÓN:
Nodulo pulmonar en el segmento posterior del lobulo superior derecho , que podria coresponder a una adenopatia o a un fenomeno inflamatorio de caracter inespecifico.